Hallazgos:
Leve artefacto de movimiento. Adecuado contraste de arteria pulmonar y ramas principales. No se observa defecto de llene sugerentes de trombos. Tronco de la arteria pulmonar de calibre normal. Corazón de tamaño conservado, con una relación VD/VI menor a 1. Aorta torácica de calibre normal. Linfonodos mediastínicos de tamaño normal. Vía aérea principal permeable. No se observa imágenes de condensación. No se observa derrame pleural ni neumotórax.

Impresión diagnóstica:
Examen sin evidencias de tromboembolismo pulmonar.